TC de tórax
Hallazgos: Examen limitado por artefacto de movimiento respiratorio. Adecuada opacificación de la arteria pulmonar y sus ramas. No se observan defectos de llene en el árbol arterial pulmonar compatibles con trombos. Tronco de la arteria pulmonar de 28 mm de diámetro. Cámaras cardíacas de tamaño conservado. Relación VD/VI < 1. Grandes vasos mediastínicos de trayecto y calibre conservados. Ateromatosis aortica. No se observan linfonodos mediastínicos aumento de tamaño. Superficies pleurales y pericárdicas sin alteraciones. Árbol traqueo-bronquial principal permeable. Se mantiene el engrosamiento difuso de las paredes bronquiales, con algunas secreciones en tráquea. Hiperinsuflación pulmonar con estabilidad del enfisema panacinar. No han aparecido imágenes de condensación ni nódulos sospechosos. Esqueleto torácico sin lesiones agresivas. Persiste la lesión hepática izquierda hipodensa, sin cambios.
Impresión diagnóstica: Examen sin evidencia de tromboembolismo pulmonar. Enfisema pulmonar panacinar estable. Resto sin cambios.